Tomografía computada de tórax

Antecedentes:
Bacteremia por E. coli y enterococo sin foco conocido.

Descripción de hallazgos:
Tráquea y bronquios permeables. Banda atelectásicas subsegmentarias bilaterales. No se observan focos de condensación o derrame pleural. Aorta torácica de trayecto y calibre conservado. Placas de calcio en la pared aórtica y arterias coronarias. Aumento de calibre del tronco de la arteria pulmonar, mide 38 mm. También se observa aumento de calibre en arterias segmentarias. Corazón aumentado de tamaño. Linfonodos mediastínicos e hiliares de tamaño normal. Estructura ósea sin lesiones destructivas o infiltrativas.

Impresión:
Atelectasias subsegmentarias bilaterales. Cardiomegalia. Aumento calibre de la arteria pulmonar es sospechoso de hipertensión pulmonar. Aterosclerosis aórtica y coronaria.